Informe de TC de tórax
Hallazgos: Vía aérea principal permeable. Leve dilatación bronquial cilíndrica en el lóbulo medio. No se observa focos de condensación ni nódulos pulmonares de morfología sospechosa. Superficie pleural lisa, sin derrame. Grandes vasos mediastínicos de calibre normal. Pequeña calcificación parietal aórtica en el arco. No se observa placas cálcicas en la aorta ascendente tubular. Corazón de tamaño normal. Calcificaciones en arterias coronarias. No se observa derrame pericárdico. Linfonodos mediastínicos normales. Esqueleto torácico sin lesiones infiltrativas. La distancia mínima entre el esternón y el pericardio es de 9 mm, medido a nivel del cuerpo distal.
Impresión: Ateromatosis aortocoronaria.